Tomografía computada de tórax
Hallazgos: Árbol traqueo-bronquial principal permeable. No se observa focos de condensación. Los nódulos pulmonares visualizados previamente no presenta cambios de morfología ni tamaño. No han aparecido nuevos nódulos. Superficies pleurales y pericárdica sin alteraciones. Corazón de tamaño normal. Grandes vasos mediastínicos de calibre y trayecto normales. No se identifica linfonodos mediastínicos aumentados de tamaño. Esqueleto torácico sin lesiones traumáticas ni infiltrativas evidentes.
Impresión: Nódulos pulmonares bilaterales estables.